Tomografía computada de tórax

Hallazgos:
Árbol tráqueo-bronquial principal permeable. Grandes vasos mediastínicos de trayecto y calibre normal. Placas ateromatosas calcificadas en las paredes aorticas. Nódulo en el segmento apical del lobulo superior derecho, de 15 mm de diámetro en el eje mayor, con gruesa calcificación central. Otro nódulo completamente calcificado de 3 mm en el segmento posterior del lobulo superior derecho. Escasas imágenes de enfisema centrolobulillar. No se observa derrame pleural. No se observa linfonodos mediastínicos aumentados de tamaño. Linfonodo precarinal calcificado. Corazón de tamaño normal. Abundantes calcificaciones en arterias coronarias.

Impresión:
Ateromatosis calcica aortica y coronaria. Nodulos pulmonares calcificados, de aspecto benigno. Leve enfisema pulmonar.